Descripción de hallazgos:
Examen limitado por artefacto de movimiento respiratorio y adquisición en espiración. Vía aérea principal permeable. Atelectasia parcial de los lóbulos inferiores, de menor cuantía que en examen previo. Quiste aéreo de pared fina en el lóbulo inferior derecho de 23 mm, sin cambios. Derrame pleural laminar bilateral. Grandes vasos mediastínicos permeables. Arteria subclavia derecha aberrante, como variante anatómica. Corazón de tamaño normal, la aurícula derecha desplazada por el ascenso diafragmático secundario a aumento de tamaño del hígado. No se observa adenopatías. Sonda enteral avanzada a abdomen. Nódulo tiroideo derecho, también sin cambios. Catéter yugular derecho con extremo distal en vena cava superior. Sin lesiones óseas de carácter agresivo.